Tomografía computada de tórax

Hallazgos:
Pulmones adecuadamente insuflados. Tráquea y bronquios principales permeables. Estructuras vasculares mediastínicas de calibre normal, permeables. Mínimas placas de ateromas calcificadas a nivel del arterias coronarias, aorta ascendente y a nivel del arco aórtico. Se observa una adenopatía pre vascular de 1.4 cm de diámetro , sin variaciones significativas . No se observan otras adenopatías mediastínicas. Parénquima pulmonar sin alteraciones. Corazón de tamaño normal.

Impresión diagnóstica:
Control de linfoma, adenopatía pre vascular sin cambios significativos.